TC DE TÓRAX

HALLAZGOS:
Árbol traqueo-bronquial principal permeable. Pulmones adecuadamente insuflados, sin imágenes de condensación. Nódulo de 5 mm en el segmento medial del lóbulo medio (imagen 81) sin cambios. Nódulos calcificados de 3 mm en el lóbulo medio (imagen 83) sin cambios. Opacidad nodular paracisural alargada derecha, posiblemente linfonodo intrapulmonar, sin cambios. Superficies pleurales y pericardio sin alteraciones. Corazón de tamaño normal. Grandes vasos mediastínicos de trayecto y calibre normales. No se observa linfonodos mediastínicos aumentados de tamaño. Esqueleto torácico sin lesiones traumáticas ni infiltrativas evidentes.

IMPRESIÓN:
Nódulos pulmonares derechos, estables desde 2011.